Tomografía computada de tórax
Hallazgos: Examen técnicamente adecuado, con buena opacificación de la arteria pulmonar y sus ramas. No se observan defectos de llene en el árbol arterial pulmonar compatibles con trombos. Tronco de la arteria pulmonar de 29 mm de diámetro, en el límite superior de la normalidad. Cardiomegalia, con relación VD/VI < 1. Grandes vasos mediastínicos de calibre y trayecto normales. Linfonodos paratraqueales inferiores menores a 10 mm, de carácter inespecífico. Superficies pleurales y pericardio sin alteraciones. Árbol traqueo-bronquial principal permeable. Engrosamiento septal liso en ambos campos pulmonares, de aspecto congestivo. Pulmones adecuadamente insuflados, sin imágenes de condensación ni nódulos. Espondilosis dorsal. No se observan lesiones óseas traumáticas ni destructivas en el esqueleto torácico. Prótesis mamarias bilaterales.
Impresión: Examen sin evidencias de tromboembolismo pulmonar. Signos de congestión pulmonar. Cardiomegalia. Espondilosis dorsal.